Informe de TC de tórax
Hallazgos: · Anillo valvular aórtico: 30 mm. · Porción sinusal: 51 mm. · Unión sino tubular: 39 mm. · Aorta ascendente proximal: 34 mm. Arco aórtico y aorta descendente de calibre normal. No se observan imágenes de flap de disección ni hematoma intramural. Placas de ateromas no calcificadas con superficie irregular en aorta descendente. Tronco supraaórticos de trayecto y calibre conservado. Origen bovino de arteria carótida común izquierda, como variante. Corazón de tamaño normal. Pericardio sin alteraciones. No se identifican linfonodos mediastínicos aumentados de tamaño. Árbol tráqueo bronquial principal permeable. Pulmones adecuadamente insuflados. No se observa un foco de condensación ni nódulos mayores a 3 mm. Opacidades lineales biapicales, probablemente cicatriciales. Bandas atelectásicas subsegmentarias en los segmentos lateral del lóbulo medio y lingular inferior. Superficies pleurales sin alteraciones. Dos lesiones focales hepáticas, hipodensas menores a 10 mm de naturaleza indeterminada.
Impresión: Aneurisma de la raíz aórtica, sin cambios respecto al estudio previo.